TC DE TÓRAX

HALLAZGOS:
Artefacto de movimiento respiratorio, que disminuye la calidad de imagen. Árbol traqueo-bronquial principal permeable. No se identifican focos de condensación ni nódulos. Superficies pleurales sin alteraciones. Corazón de tamaño normal. Pericardio fino. Grandes vasos mediastínicos de calibre y trayecto normal. Origen común para la arteria braquiocefálica derecha y arteria carótida común izquierda. No se observan adenopatías hiliares o mediastínicas. Reservorio de quimioterapia en región pectoral derecha con extremo distal del catéter en aurícula derecha. Esqueleto sin lesiones de aspecto agresivo.

IMPRESIÓN DIAGNÓSTICA:
Sin evidencia de diseminación torácica.